Tomografía computada de tórax

Hallazgos:
Árbol tráqueo-bronquial principal permeable. Grandes vasos mediastínicos de trayecto y calibre normal. Aorta con calcificaciones parietales. Tronco de la arteria pulmonar, mide 30 mm a nivel de la bifurcación. Pulmones bien insuflados, sin imágenes de condensación. Dos nódulos calcificados ubicados en los segmentos medial y lateral del LMD, miden 3 mm y otros paracisurales menores de 4 mm de diámetro con aspecto de linfonodos intrapulmonares. No se observa derrame pleural. Nódulo solido de 2,4 x 1,5 x 0,9 cm en mediastino anterior. Linfonodos paracardiacos derechos, el mayor de 6 mm, sin cambios. Corazón de tamaño levemente aumentado. Arterias coronarias con calcificaciones parietales.

Impresión:
Nódulos pulmonares derechos de aspecto benigno. Nódulo solido mediastinico anterior ¿adenopatía? ¿lesión tímica? Leve cardiomegalia. Ateromatosis cálcica de la aorta y coronarias.